TC DE TÓRAX

HALLAZGOS:
Árbol traqueo-bronquial principal permeable. Pulmones adecuadamente insuflados, sin imágenes de condensación Persiste un nódulo pulmonar sólido de 7 mm en el segmento basal anteromedial del lóbulo inferior izquierdo, de bordes parcialmente definidos, con tenue vidrio esmerilado adyacente (Imagen 210). Este nódulo es parcialmente comparable con el estudio previo dado el diferente grosor de corte y artefactos de movimiento en el estudio anterior, sin embargo no presentaría cambios significativos. Superficies pleurales y pericardio sin alteraciones. Corazón de tamaño normal. Grandes vasos mediastínicos de calibre normal, tronco de la arteria pulmonar de 27 mm. Se observa como variante anatómica una arteria subclavia derecha aberrante. Se observan algunas ateromatosas calcificadas en la aorta torácica. No se observan linfonodos mediastínicos aumentados de tamaño. Espondilosis dorsal, resto del esqueleto torácico sin lesiones.

IMPRESIÓN:
Nódulo pulmonar en el lóbulo inferior izquierdo de naturaleza indeterminada. Se sugiere controlar en 6 meses. Ateromatosis aortica calcificada.